TOMOGRAFÍA COMPUTADA DE TÓRAX
DESCRIPCIÓN DE HALLAZGOS: Examen técnicamente adecuado, con buena opacificación de la arteria pulmonar y sus ramas. No se observan defectos de llene en el árbol arterial pulmonar compatibles con trombos. Tronco de la arteria pulmonar de 30 mm de diámetro. Relación arteria pulmonar/aorta ascendente < 1. Cámaras cardiacas de tamaño conservado, con relación VD/VI < 1. Grandes vasos mediastínicos sin alteraciones. No se observan linfonodos mediastínicos aumentados de tamaño. Superficies pleurales y pericardio sin alteraciones. Vía aérea principal permeable. No se observa focos de condensación ni nódulos pulmonares mayores de 3 mm. Esqueleto torácico sin lesiones infiltrativas.
IMPRESIÓN: Leve dilatación del tronco de la arteria pulmonar, inespecífico, sin presencia de otros signos sugerentes de hipertensión pulmonar.